Hallazgos:
Adecuada opacificación de la arteria pulmonar y sus ramas. No se observa defectos de llenado endoluminales sugerentes de trombos. El tronco de la arteria pulmonar mide 25 m de diámetro. Corazón de tamaño normal. No hay derrame pericárdico. Aorta y ramas principales de calibre conservado. No se observa linfonodos mediastínicos mayores de 10 mm de diámetro. Disminución de volumen de ambos lóbulos inferiores y lóbulo medio mayor a derecha, secundario a la presencia de hernia diafragmática anteromedial derecha, por la que protruyen parte del colon transverso y tejido adiposo. Pequeños focos en vidrio esmerilado a derecha asociados a bandas atelectásicas subsegmentarias basales. No se observa derrame pleural. Hernia hiatal por deslizamiento.

Impresión diagnóstica:
Examen negativo para TEP. Hernia diafragmatica a derecha con contenido de colon transverso y tejido adiposo. Hernia hiatal por deslizamiento. Focos de vidrio esmerilado a derecha que pueden ser de origen infeccioso.